Tomografía computada de tórax

Descripción de hallazgos:
Tráquea y bronquios principales permeables. Bronquiectasias y bronquiolectasias bilaterales con predominio basal, asociadas a engrosamiento bronquial, que impresióna menos acentuado que en el estudio previo. Escaso enfisema paraseptal apical, estable. Han aparecido focos de condensación parchados periféricos y peribroncovasculares apicales bilaterales más acentuados a la derecha, asociados a opacidad en vidrio esmerilado, y engrosamiento septal. Disminución de tamaño y densidad de los focos de condensación en la língula, lóbulo medio y lóbulos inferiores. El foco lingular inferior presenta un área tumefacta y baja densidad sugerente de necrosis. Tronco de la arteria pulmonar de 24 mm de diámetro. Cámaras cardiacas de tamaño conservado, con relación VD/VI < 1. Grandes vasos mediastínicos sin alteraciones. Escasas placas ateromatosas calcificadas en el arco aórtico. No se observan linfonodos mediastínicos aumentados de tamaño. Escaso derrame pleural bilateral, actualmente laminar. Atelectasias pasivas bibasales. Leve engrosamiento pleural apical bilateral, estable. Esqueleto torácico sin evidencia lesiones infiltrativas ni traumáticas.

Impresión:
Patrón de relleno alveolar multifocal, en distintas localizaciones con respecto al control previo, puede corresponder a neumonía en organización. Uno los focos presenta un área sugerente de necrosis en la región central de la língula. Derrame pleural laminar bilateral.